TC de tórax
Hallazgos: Árbol traqueo bronquial principal permeable. Nódulo calcificado de 3 mm de diámetro en el segmento apical del lóbulo superior derecho. Nodulo subpleural de 3 mm en el segmento posterior del lobulo superior derecho. Nódulo de 1.6 mm de diámetro en el segmento apical del lóbulo superior derecho. Nódulo de 3 mm de diámetro en el segmento medial del lóbulo medio. Nódulo de 2.5 mm de diámetro subpleural en el segmento lingular superior. Nódulo de 3 mm de diámetro en el segmento anterior del lóbulo superior izquierdo. Las estructuras vasculares mediastínicas no presentan alteraciones. Ascenso gástrico retroesternal. Catéter venoso con su extremo distal en vena cava superior. Cámaras cardíacas de tamaño normal. Derrame pericárdico laminar. En el análisis retrospectivo todos los pequeños nódulos milimétricos descritos estaban presentes en examen previo y no presentan cambios significativos. No se observan linfonodos mediastínicos aumentados de tamaño.